INFORME DE TC DE TÓRAX

HALLAZGOS:
Vía aérea central permeable. Parénquima pulmonar de volumen y arquitectura conservados, escasas opacidades centrolobulillares en lóbulo inferior izquierdo de aspecto de bronquiolitis infecciosa, no confluentes. No observo nódulos pulmonares sospechosos. Reservorio subcutáneo en tercio superior a izquierda con extremo catéter en vena cava superior. Corazón y vasos mediastínicos sin alteraciones. No se observan adenopatías mediastínicas.

IMPRESIÓN:
No se demostró evidencia de diseminación torácica de primario conocido. Focos de bronquiolitis en lóbulo inferior izquierdo.